HALLAZGOS: Tráquea y bronquios principales permeables. En el parénquima pulmonar persisten nódulos no calcificados, dos nódulos de 2 mm en contacto con la pleura, uno en el segmento anterior del lóbulo superior derecho y el segundo en el segmento basal lateral del lóbulo inferior derecho. Un nódulo de 4 mm en el plano cisural mayor a derecha, segmento basal anterior del lóbulo inferior, estos nódulos no han variado al comparar con el control previo. No se observan otros nódulos pulmonares, áreas de condensación ni signos de enfermedad pulmonar intersticial. No se demuestra adenopatías mediastínicas. Estructuras vasculares mediastínicas de calibre normal. Corazón de tamaño normal. No hay alteración pericárdicas. Reservorio de quimioterapia en pared torácica superior izquierda, catéter con extremo distal a nivel de vena cava superior.
IMPRESIÓN DIAGNÓSTICA: Control de Ca de colon, pequeños nódulos pulmonares estables.